TC de tórax
Hallazgos: Árbol traqueo-bronquial principal permeable. Tubo traqueal con extremo distal a 40 mm de la carina. Disminución significativa del neumotorax derecho. Han regresado las opacidades de relleno alveolar del lóbulo superior y basal del lóbulo inferior derecho. Ha aparecido leve derrame pleural bilateral, mayor la derecha, sin realce de las hojas pleurales. Tubo de drenaje pleural que ingresa por el tercer espacio intercostal derecho con extremo distal en el segmento posterior de lóbulo superior derecho. Corazón de tamaño normal. No se observa derrame pericárdico. Disminución del neumomediastino. Grandes vasos mediastínicos de trayecto y calibre conservados. No se observan linfonodos mediastínicos aumentados de tamaño. Aumento de volumen de partes blandas adyacente a los sitios de fractura conminuta del 2º , 3º y 4° arcos costales, de alta densidad y sin pared delimitada que sugieran colección, con aspecto sugerente de hematoma, de mayor volumen que estudio previo lo que puede guardar relación con cambios postquirúrgicos. Elementos de osteosíntesis en el 3°, 4° y 5° arcos costales. Ha disminuido significativamente el enfisema de partes blandas de la pared torácica y región cervical. Catéter venoso subclavio derecho con extremo distal en vena cava superior. Sonda enteral con extremo distal avanzado en estómago. Persiste imagen de fractura conminuta de la escápula derecha con importante aumento volumen de la parte blandas periescapulares, Corchetes de sutura dermica en la pared torácica derecha. Resto del examen sin variación.
Impresión diagnóstica: Leve derrame pleural bilateral, no visible en estudio previo. Tubo de drenaje pleural bien posicionado. Aumento de partes blandas adyacente a los sitios de fractura del segundo, tercer y cuarto arco costal derecho, con aspecto de hematoma. Atelectasias bibasales. Diminución significativa del neumotórax derecho y neumomediastino, así como también el enfisema de partes blandas de la pared torácica y región cervical.